Tomografía computada de tórax

Hallazgos:
Vía aérea central permeable. Fibrosis cortical localizadas en el vértice y la región anterior del campo pulmonar derecho, secundario a radioterapia. No hay masas pulmonares ni áreas de condensación. Vasos mediastínicos y cavidad cardíaca de calibre y configuración habitual. No hay derrame pleural ni pericárdico. Cambios post mastectomía derecha. No observo adenopatías mediastínicas ni supraclaviculares. No se demostró lesión ósea destructiva torácica.

Impresión diagnóstica:
Sin evidencia de diseminación torácica.